Tomografía computada de tórax
Hallazgos: Árbol traqueo-bronquial principal permeable. No se observan imágenes de condensación ni nódulos sospechosos. Superficies pleurales y pericardio sin alteraciones. Corazón de tamaño normal. Grandes vasos mediastínicos de trayecto y calibre normales. No se observa linfonodos mediastínicos aumentados de tamaño. Linfonodo de 8 mm paraesofágico inferior, inespecífico. Lesión hipodensa en el cuerpo vertebral de T1, de bordes bien definidos escleróticos, de aspecto no agresivo. Nódulo sólido de 7 mm en región mamaria derecha, inespecífico. Hernia diafragmática posterior bilateral con contenido adiposo, sin signos de complicación. Lesión hipodensa hepática de 6 mm en el segmento IV, inespecífica. Focos de adelgazamiento del parénquima renal izquierdo, de aspecto cicatricial.
Impresión diagnóstica: Examen sin hallazgos de diseminación pulmonar.